TC de tórax
Hallazgos: Vía aérea principal permeable. Algunas bronquiectasias cilíndricas en los lóbulos inferiores y lóbulo medio y fenómenos de impactación mucosa de la vía aérea distal. No se observa focos de condensación. Leve enfisema centrolobulillar. Pequeños nódulos pulmonares periféricos de hasta 4 mm en los lóbulos superiores y en menor medida en el lóbulo inferior izquierdo. No se observa derrame pleural. Grandes vasos mediastínicos permeables. Extensas placas de ateroma calcificadas parietales aórticas y en troncos supraaórticos. Algunas placas de superficie irregular hipodensas en la aorta descendente. Corazón levemente aumentado de tamaño. Aumento de grosor de la pared del VI. Calcificación del anillo mitral y calcificaciones coronarias. No se observa adenopatías mediastínicas. Tiroides aumentada de tamaño, con nódulos bilaterales, especialmente en el lóbulo derecho, que se extienden al mediastino superior. Acuñamiento y esclerosis de cuerpos vertebrales T6, T12 y L3, con mal alineamiento del muro posterior a nivel de T12, que comprime el canal raquídeo.
Impresión diagnóstica: Leve enfisema pulmonar. Pequeños nódulos pulmonares bilaterales de naturaleza indeterminada, pudieran ser inflamatorios de la vía aérea pequeña. Ateromatosis aortocoronaria. Bocio nodular. Acuñamientos vertebrales dorsales y lumbares.